Tomografía computada de tórax

Descripción de hallazgos:
Árbol traqueo-bronquial principal permeable. Leve engrosamiento en el aspecto posterior de la tráquea distal, que posiblemente corresponda a secreciones. Tubo endotraqueal bien posicionado. Hidroneumotórax a derecha de leve cuantía y derrame pleural laminar a izquierda. Atelectasia parcial de los lóbulos inferiores. Tenues opacidades en vidrio esmerilado en los segmentos anteriores de los lóbulos superiores, inespecíficas, posiblemente inflamatorias. No se observa nódulos sospechosos. No se observan linfonodos mediastínicos mayores de 10 mm. Linfonodos paracardiacos derechos de hasta 6 mm. Corazón de tamaño normal. Pericardio sin alteraciones. Tronco de la arteria pulmonar de calibre aumentado, mide 31 mm. Restantes grandes vasos mediastínicos de trayecto y calibre normal. Ateromatosis calcificada de arterias aorta y coronarias. Catéter venoso central yugular derecho con extremo posicionado en vena cava superior. Esqueleto torácico normal. Sonda enteral con extremo distal en abdomen.

Impresión:
Hidroneumotorax derecho leve y derrame pleural laminar izquierdo Atelectasias bibasales. Ateromatosis cálcica aortocoronaria.